INFORME DE TC DE TÓRAX

HALLAZGOS:
Árbol tráqueo-bronquial principal permeable. Contenido a nivel del bronquio para el lóbulo inferior derecho que impresiona corresponder a secresiones Grandes vasos mediastínicos de trayecto y calibre normal. Pulmones bien insuflados Foco de condensación neumónica en el LID. Leve derrame pleural derecho. No se observa linfonodos mediastínicos aumentados de tamaño. Adenopatiías hiliares derechas de hasta 10 mm Corazón de tamaño normal. Sonda de alimentación nasoenteral a nivel esofágico

IMPRESIÓN:
Foco de condensación en el LID asocaido a leve derrame pleural